Informe de TC de tórax
Hallazgos: Árbol tráqueo-bronquial principal permeable. Grandes vasos mediastínicos de trayecto y calibre normal. Pulmones bien insuflados, sin sombras de condensación ni nódulos. No se observa derrame pleural. No se observa linfonodos mediastínicos aumentados de tamaño con este método de estudio no contrastado. Adenopatias subclavias y axilares bilaterales. Corazón de tamaño normal. Incidentalmente se identifica en los segmentos visibles de ambos riñones litiasis no obstructiva, menor de 4 mm.
Impresión: Examen sin hallazgos patológicos en órganos torácicos. Litiasis renal bilateral no obstructiva. Adenopatias subclavias y axilares bilaterales.